Descripción de hallazgos: Árbol traqueo-bronquial principal permeable. Pulmones sin imágenes de condensación. En el segmento superior del lóbulo inferior izquierdo se identifica un nódulo sólido, de contornos mal definidos que mide 9 mm. Otro pequeño nódulo en la lingula de 4 mm, de bordes algo espiculados. Cumulo de pequeños nodulillos centrolobulillares en la lingula, todos menores de 5 mm. Bandas atelectásicas en los segmentos posterior del lóbulo superior derecho y en el segmento laterobasal del lóbulo inferior derecho. Moderado enfisema centrolobulillar bilateral. Superficies pleurales y pericardio sin alteraciones. Corazón de tamaño normal. Grandes vasos mediastínicos de trayecto y calibre normales. La aorta ascendente mide 39 mm. Ateromatosis aorto-coronaria. No se observan linfonodos mediastínicos aumentados de tamaño. Fracturas del decimo arco costal anterior derecho y del onceavo y doceavo arcos costales posteriores derechos.
Impresión: Fracturas costales derechas. Moderado enfisema bilateral. Nódulos pulmonares izquierdos de naturaleza indeterminada. Se sugiere controlar. Bandas atelectásicas bilaterales. Ateromatosis aorto-coronaria.